TOMOGRAFÍA COMPUTADA DE TÓRAX

HALLAZGOS:
Examen técnicamente adecuado, con buena opacificación de la arteria pulmonar y sus ramas. No se observa defectos de llene en el árbol arterial pulmonar compatibles con trombos. Tronco de la arteria pulmonar de 24 mm de diámetro. Cámaras cardiacas de tamaño conservado, con relación VD/VI < 1. Restantes vasos mediastínicos sin alteraciones. Linfonodos mediastínicos de hasta de 10 mm a nivel subaórtico. Algunos linfonodos hiliares derechos de hasta 7 mm. Superficies pleurales y pericardio sin alteraciones. Árbol traqueo-bronquial principal permeable. Discreto engrosamiento de las paredes bronquiales. Pulmones adecuadamente insuflados, sin imágenes de condensación ni nódulos sospechosos. Mínimo enfisema paraseptal y centrolobulillar. Atelectasias lineales en lóbulo medio y língula. Esqueleto torácico sin lesiones traumáticas ni infiltrativas evidentes. Elementos de osteosíntesis en húmero derecho.

IMPRESIÓN DIAGNÓSTICA:
Examen sin evidencias de tromboembolismo pulmonar. Mínimo enfisema pulmonar.